Informe de TC de tórax
Hallazgos: Adecuado contraste a nivel de arteria pulmonar y ramas segmentarias, pero hay significativo artefacto de movimiento que limita la valoración de las bases. No se observan defectos de llene sugerentes de trombos. Arteria pulmonar a nivel de la bifurcación de calibre conservado, mide 28 mm. Cámaras cardiacas de tamaño normal, sin desviación de septo y con relación VD/VI menor a 1. Aorta permeable y de calibre normal. Tráquea permeable. Ocupación completa por secreciones de los bronquios interlobar, para língula y lóbulo inferior izquierdo. Focos de condensación que comprometen los segmentos basales posteriores de los lóbulos inferiores, ápicoposterior del lóbulo superior izquierdo y el segmento lingular inferior, asociados a opacidades de relleno alveolar en lóbulos medio e inferior derecho. No se observa derrame pleural. No se observa linfonodos mediastínicos aumentados de tamaño. Catéter yugular derecho con extremo a nivel yugular distal. Aumento difuso de la densidad del tejido adiposo mediastinico y subcutáneo.
Impresión: Examen sin evidencias de tromboembolismo pulmonar. Focos de condensación bibasales, lingular y en lóbulo superior izquierdo. Tapón mucoso bronquial en LII.